Hallazgos:
Árbol traqueobronquial principal permeable. Han disminuido en forma significativa los focos de condensación de predominio periférico siendo reemplazadas por areas de atenuación en vidrio esmerilado. En las zonas donde ha disminuido el componente de condensación se ha hecho evidente patrón perilobulillar sugerente de neumonia organizada. Escasas imagenes de septos interlobulillares engrosados. Persiste una zona de destrucción quiística en el lobulo inferior izquierdo, de pared engrosada en su polo inferior, sin cambios significativos. Adyacente y caudal a esta se observa engrosamientos nodulares, el mayor de 14 mm. Disminución de las adenopatías hiliares y mediastínicas Leve derrame pleural izquierdo, de similar cuantía. Grandes vasos mediastínicos de calibre trayecto normales. Corazón de tamaño normal. Calcificaciones en arterias coronarias. No se observan linfonodos mediastínicos ni hiliares aumentados de tamaño. Lesionen óseas mixtas de predominio lítico en 8ª y 10º cuerpo vertebral dorsal, sin cambios.

Impresión:
Regresión significativa de los focos de condensación periféricos bilaterales, posiblemente neumonia organizada. Disminución de las adenopatías hiliares y mediastínicas Area de destrucción quística de pared engrosada en LII, posiblemente corresponde a lesión primaria (no contamos con examen previo a tratamiento para comparar). Leve derrame pleural izquierdo, sin cambios. Lesiones óseas en columna dorsal de aspecto sospechoso, sin cambios.